TC de tórax
Descripción de hallazgos: Examen técnicamente adecuado, con buena opacificación de la arteria pulmonar y sus ramas. Defectos de llene central en ramas de la arteria pulmonar para el segmento posterior del lóbulo superior derecho, ramas subsegmentarias para el lóbulo superior izquierdo, y ramas segmentarias para la língula y lóbulo inferior izquierdo. Tronco de la arteria pulmonar de 20 mm de diámetro. Cámaras cardiacas de tamaño conservado, con relación VD/VI < 1. Grandes vasos mediastínicos sin alteraciones. No se observan linfonodos mediastínicos aumentados de tamaño. Superficies pleurales y pericárdica sin alteraciones. Árbol traqueo-bronquial principal permeable. En los segmentos basales del lóbulo inferior derecho se observan múltiples focos de relleno alveolar de distribución central con tendencia a formar condensaciones, sin identificarse cavitaciones. Atelectasia subsegmentaria en el lóbulo inferior izquierdo, con opacidades en vidrio esmerilado y focos de condensación de distribución periférica en forma de cuña, compatibles con áreas de isquemia - infarto pulmonar. No se observan nódulos pulmonares de carácter sospechoso. Esqueleto torácico sin lesiones traumáticas ni infiltrativas evidentes.
Impresión: Compatible con tromboembolismo pulmonar de aspecto reciente, en ramas para ambos lóbulos superiores, língula y lóbulo inferior izquierdo, sin signos de sobrecarga ventricular. Isquemia- infarto pulmonar subsegmentario en el lóbulo inferior izquierdo. Focos de condensación en el lóbulo inferior derecho.